Tomografía computada de tórax

Descripción de hallazgos:
Derrame pleural derecho masivo, con densidad espontánea entre 22 y 25 UH, con algunos lóculos en el lóbulo superior asociado a atelectasia completa de los lóbulos inferior derecho y medio y discreta desviación del mediastino hacia contralateral. En el borde mediastínico de la región apical se identifica un engrosamiento pleural irregular, concéntrico, con un nódulo de 10 mm. Pulmones sin imágenes de condensación ni nódulos sospechosos. Áreas en vidrio esmerilado focales en la língula (imágenes 69 y 88). Enfisema centrolobulillar y paraseptal moderado. Resto del árbol tráqueo-bronquial principal permeable. Corazón de tamaño normal. Mínimo derrame pericárdico. Grandes vasos mediastínicos de trayecto y calibre normal. Placas de ateroma parietales aórticas y de troncos supraaórticos. No se observa linfonodos mediastínicos mayores a 10 mm. Existen linfonodos paratraqueales superiores derechos, pero menores a 10 mm. Secuelas de fracturas costales posteriores derechas. No se observa lesiones óseas destructivas.

Impresión:
Derrame pleural masivo derecho con signos de loculación y atelectasia de LID y LM. Engrosamiento pleural apical derecho, pudiera ser de origen neoplásico. Áreas focales en vidrio esmerilado en la língula, pueden tener un origen inflamatorio, se sugiere controlar. Enfisema pulmonar. Mínimo derrame pericárdico.